HALLAZGOS:
Tráquea y bronquios principales permeables, de calibre normal, con algunas secreciones mucosas en la tráquea. Pequeño traqueocele posterolateral derecho. Algunas áreas de opacidad en vidrio esmerilado peribroncovasculares en lóbulos medio e inferior derecho. Sin condensación, nódulos, derrame pleural ni neumotórax. No se observa linfonodos mediastínicos mayores de 10 mm. Corazón de tamaño normal. Grandes vasos mediastínicos de trayecto y calibre normal. Ateromatosis con placas calcificadas en arco aórtico y vasos supraaórticos. Esqueleto torácico sin lesiones infiltrativas. Hígado de tamaño y densidad normal, en segmento IVA se observa lesión de aspecto quístico de 5 mm.

IMPRESIÓN DIAGNÓSTICA:
Opacidades en vidrio esmerilado en lóbulo medio e inferior derecho, de aspecto inflamatorio. Ateromatosis aórtica.